Informe de TC de tórax
Hallazgos: Vía aérea central permeable. Tubo traqueal a 37 mm de la carina. Contenido mucoso en tráquea y bronquios principales. Engrosamiento parietal bronquial. Han aparecido tenues opacidades centrolobulillares periféricas con atenuación en vidrio esmerilado, predominantemente en lóbulos superiores, asociado a vidrio esmerilado difuso y engrosamiento septal liso. Atelectasia parcial del lóbulo inferior izquierdo. Se ha instalado un tubo de pleurostomía por vía intercostal anterolateral derecha, con extremo distal en el aspectode la cavidad pleural derecha, en relación al derrame. Segundo tubo de pleurostomía derecha, sin variaciones significativas de posición. El derrame pleural derecho ha disminuido, especialmente el bolsillo anterior. Leve neumotórax derecho. Ha aumentado el derrame pleural izquierdo, actualmente moderado. Enfisema de partes blandas torácico derecho. Adenopatías hiliares y mediastínicas sin cambios. Sonda enteral avanzada a estómago. Catéter central periférico derecho con extremo en vena cava superior y catéter doble lumen yugular izquierdo con extremo en vena braquiocefálica derecha. Signos de edema de la pared torácica toracoabdominal. Ascitis leve. El resto del estudio no ofrece variaciones significativas que consignar.
Impresión diagnóstica: Disminución del derrame pleural derecho. Neumotórax derecho leve. Aumento del derrame pleural izquierdo. Signos de edema pulmonar.